TOMOGRAFÍA COMPUTADA DE TÓRAX
HALLAZGOS: Árbol traqueo-bronquial principal permeable. Similar magnitud del moderado enfisema centrolobulillar. Persisten las tenues opacidades centrolobulillares en vidrio esmerilado compatibles con bronquiolitis respiratoria. Nódulos pulmonares derechos con aspecto de linfonodos sin cambios (imágenes 138, 139, 165, 180). No han aparecido imágenes de condensación del parénquima pulmonar, ni nódulos sospechosos. Superficie pleural y pericardio sin alteraciones. Corazón de tamaño conservado. Escasa calcificaciones en válvula aórtica. Grandes vasos mediastínicos de trayecto normal. Dilatación de la aorta ascendente, mide hasta 42 mm. Calcificaciones parietales de la aorta torácica. Linfonodos mediastínicos de tamaño conservado. No se observan lesiones óseas traumáticas ni destructivas. Catéter con reservorio en hemitórax superior derecho con extremo en vena cava superior.
IMPRESIÓN: Estudio sin evidencia diseminación torácica de primario conocido. Enfisema centrolobulillar moderado y signos de bronquiolitis respiratoria sin cambios. Ateromatosis aórtica. Calcificación en válvula aórtica. Dilatación de la aorta ascendente.